Tomografía computada de tórax
Hallazgos: Cánula de traqueostomía bien posicionada. En el territorio vascular pulmonar no se observan defectos de llene que sugieran tromboembolismo. El tronco de la arteria pulmonar mide 28 mm. Corazón de tamaño normal. La relación ventrículo derecho-ventrículo izquierdo es menor de 1. Pericardio sin alteraciones. Aorta torácica de trayecto y calibre conservado. Arteriosclerosis aórtica. Linfonodos hiliares y mediastínicos de tamaño normal, algunos de ellos calcificados. Engrosamiento de la pared de la tráquea, bronquios lobares y algunos segmentarios, concordante con el antecedente clínico, asociado a estenosis moderada. En el parénquima no se observan focos de condensación. Atelectasia en el segmento lingular inferior. No se observa derrame pleural. Fracturas costales bilaterales de aspecto antiguo.
Impresión diagnóstica: Examen sin evidencias de tromboembolismo pulmonar. Estenosis y engrosamiento de la vía aérea secundario a su enfermedad de base (policondritis recidivante). Atelectasia en la língula.